Descripción de hallazgos:
Examen con artefactos de movimiento respiratorio hacia las bases pulmonares. Árbol traqueo-bronquial principal permeable. Secreciones traqueales y en bronquio fuente derecho. Tubo de traqueostomía bien situado. Atelectasia basal posterior izquierda. Han disminuido las opacidades en vidrio esmerilado bilaterales de los lóbulos superiores y lóbulo medio. Persistencia de imagen nodular alveolar subpleural del segmento posterior del lóbulo superior derecho de 9 mm. Aumento del relleno alveolar lóbulo inferior derecho. No se observa opacidad en la língula, descrita en estudio previo. Actualmente no se observa derrame pleural. Tubo pleural derecho con trayecto a nivel de la cisura menor. Corazón de tamaño normal. No se observa derrame pericárdico. Calcificaciones del anillo mitral. Grandes vasos mediastínicos de trayecto y calibre normales. Calcificaciones parietales aórticas. Linfonodos paratraqueales inferiores, subcarinales, hiliares derechos y retrocrurales sin variación significativa de tamaño. Esqueleto torácico sin lesiones traumáticas ni infiltrativas evidentes. Catéter venoso subclavio izquierdo, con extremo distal en vena cava superior. Sonda enteral con extremo distal en estómago. Pequeña hernia hiatal por deslizamiento.

Impresión:
Disminución de las opacidades en vidrio esmerilado y regresión del foco de la língula. Aumento del relleno alveolar en lóbulo inferior derecho.